Informe de TC de tórax
Descripción de hallazgos: Arbol traqueo-bronquial principal permeable, con algunas secreciones a nivel traqueal. No se observan imágenes de condensación ni nódulos mayores de 3 mm. Superficies pleurales y pericardio sin alteraciones. Corazón de tamaño normal. Grandes vasos mediastínicos de trayecto y calibre normal. Linfonodos mediastínicos pretraqueales y aortopulmonares de hasta 8 mm. Esqueleto torácico sin lesiones.
Impresión: Examen sin hallazgos significativos.